DESCRIPCIÓN DE HALLAZGOS:
No se identifican linfonodos mediastínicos, hiliares ni axilares mayores de 10 mm. Corazón de tamaño normal. No hay signos de derrame pericárdico. Tronco de la arteria pulmonar, prominente, alcanza 3.4 cm de diámetro transverso máximo. Aorta torácica de calibre conservado. Volúmenes pulmonares conservados, sin identificarse opacidades de aspecto patológico. Pequeño nódulo calcificado de 3 mm en el segmento apicoposterior del lóbulo pulmonar superior izquierdo.